DESCRIPCIÓN DE HALLAZGOS: Vía aérea principal permeable. No se observan focos de condensación. Pequeños nódulos bilaterales menores de 4 mm sin cambios desde 2017. No han aparecido nuevos nódulos. Superficies pleurales y pericardio sin alteraciones. Corazón de tamaño normal. Calcificaciones coronarias y del plano valvular aórtico. Grandes vasos mediastínicos de trayecto calibre normal. Calcificaciones parietales aórticas y supraaórticas. Pequeñas adenopatías paracardíacas derechas y subaórtica, sin cambios. Pequeños linfonodos calcificados paratraqueales e hiliares derechos, sin cambios. Tiroides aumentada de tamaño a expensas de nódulos bilaterales, sin cambios. Calcificación mamaria derecha, sin cambios. No se observan lesiones óseas de aspecto agresivo. Anclas humerales derechas. Secuelas de fracturas costales anteriores derechas.
IMPRESIÓN DIAGNÓSTICA: Pequeños nódulos bilaterales de evolución benigna. Resto del estudio sin cambios significativos que consignar.